TC de tórax
Antecedentes: HCC del segmento IV. no se cuenta con exámenes previos.
Descripción de hallazgos: Leve artefacto por movimiento respiratorio, que disminuye la calidad de imagen. Vía aérea principal permeable. No se observa focos de condensación ni nódulos pulmonares. Atelectasias en banda bibasales. No se observa derrame pleural. Grandes vasos mediastínicos permeables y de calibre conservado. Corazón con aumento de tamaño de las aurículas. Calcificación del anillo mitral y de los velos de la válvula aórtica. También hay calcificaciones parietales de la aorta y en arterias coronarias. No se observaron adenopatías. Linfonodo hiliar derecho de 10 mm, inespecífico. Sin lesiones óseas de carácter agresivo.
Impresión diagnóstica: Sin evidencia de diseminación torácica. Dilatación biauricular. Ateromatosis aortocoronaria.